Tomografía computada de tórax
Descripción de hallazgos: Examen limitado por artefacto de respiración del paciente. Árbol tráqueo-bronquial principal permeable. Grandes vasos mediastínicos de trayecto y calibre normal. Ateromatosis cálcica del cayado aórtico. Pulmones moderadamente insuflados, sin imágenes de condensación ni nódulos. Derrame pleural leve a izquierda con atelectasia pasiva del segmento basal posterior izquierdo. No se observa linfonodos mediastínicos aumentados de tamaño. Corazón de tamaño normal.
Impresión: Derrame pleural leve a izquierda. Ateromatosis cálcica del cayado aórtico.